Informe de TC de tórax

Hallazgos:
Árbol traqueo-bronquial permeable. Pulmones adecuadamente insuflados, sin imágenes de condensación. Dos pequeños nódulos calcificados en lóbulos superiores de 2mm de diámetro, benignos. Nódulo sólido subpleural, en segmento lateral del LM (imagen 146) de 4 mm de diámetro, de bordes bien definidos, posiblemente corresponda a linfonodo intrapulmonar. Superficies pleurales y pericardio sin alteraciones. Corazón de tamaño normal. Grandes vasos mediastínicos de trayecto y calibre normales. No se observa linfonodos mediastínicos aumentados de tamaño. Osteofitos prominentes en columna dorsal, resto de esqueleto torácico sin lesiones.

Impresión diagnóstica:
Sin evidencias de diseminación secundaria.